Informe de TC de tórax

Hallazgos:
Contraste adecuado de la arteria pulmonar y sus ramas, no se observaron trombos. Tronco de la arteria pulmonar de calibre normal. Corazón de tamaño normal, no se observa derrame pericárdico. Derrame pleural bilateral leve. No se observa adenopatías. Sonda enteral avanzada a estómago. Atelectasia parcial de los lóbulos inferiores, mayor a izquierda. Vía aérea principal permeable, con engrosamiento parietal bronquial difuso e impactaciones mucosas segmentarias y subsegmentarias en lóbulos inferiores, mayores a izquierda. Enfisema pulmonar paraseptal leve y centrolobulillar moderado. No se observa focos de condensación ni nódulos de carácter sospechoso. Catéter central periférico derecho con extremo distal insinuado en vena braquiocefálica derecha. Sin lesiones óseas de carácter agresivo. Cálculo calcificado en el lumen vesicular.

Impresión:
Sin evidencias de tromboembolismo pulmonar. Atelectasia parcial de lóbulos inferiores, mayor a izquierda, con signos de obstrucción bronquial por secreciones. Enfisema pulmonar. Leve derrame pleural bilateral. Colelitiasis.